Tomografía computada de tórax
Descripción de hallazgos: Tubo traqueal bien posicionado. Arbol traqueobronquial muestra permeabilidad de la tráquea y los dos bronquios principales, con oclusión del bronquio interlobar izquierdo determinado por material hipodenso, hacia distal el lóbulo inferior presenta extensa condensación, que muestra algunas bronquiectasias y broncograma mucoso. Hay algunos bronquios segmentarios con contenido hipodenso en lóbulo inferior derecho, hay una imagen ovalada, hipodensa a distal en el segmento basal lateral del lóbulo inferior derecho, de aproximadamente 1,5 cm y que en este contexto podría corresponder a una bronquiectasia quística con impactación mucosa. Bronquiectasias cilíndricas de segmentos basales de lóbulo inferior derecho. Tenues opacidades en “vidrio esmerilado” en ambos lóbulos superiores mayor a izquierda. Tronco de la arteria pulmonar de calibre normal, se objetiva adecuada permeabilidad hasta el nivel segmentario, artefacto de movimiento que dificulta la visualización del contraste en lóbulos inferiores. Aorta descendente levemente dilatada hasta 3,8 cm. Corazón de tamaño normal. Derrame pleural izquierdo de moderada cuantía sin realce en la hoja pleural. Sonda enteral por esófago torácico con extremo distal dirigido al abdomen.
Impresión diagnóstica: Oclusión de bronquio interlobar izquierdo, con condensación post obstructiva lobar asociada. Bronquiectasias de lóbulo inferior derecho con imagen de impactación mucosa. Leve dilatación de la aorta ascendente. No se demostró tromboembolismo en este examen. Derrame pleural izquierdo de moderada cuantía.